Tomografía computada de tórax

Descripción de hallazgos:
Accidente cerebrovascular isquémico, FOP, búsqueda de neoplasia oculta. Hallazgos. Vía aérea principal permeable. Bandas atelectásicas bibasales. No se observa condensaciones ni nódulos de morfología sospechosa. Tampoco derrame pleural. Nódulo calcificado en el segmento basal lateral del lóbulo inferior izquierdo de 6 mm, benigno. Grandes vasos mediastínicos permeables y de calibre conservado. Corazón de tamaño normal, no se observa derrame pericárdico. Tampoco adenopatías. Cambios degenerativos vertebrales, no se observa lesiones óseas de carácter agresivo.

Impresión:
Sin hallazgos de significado patológico específico.